Hallazgos:
Vía aérea principal permeable. Extenso vidrio esmerilado pulmonar bilateral parcheado, peribroncovascular y periférico que compromete todos los lóbulos pulmonares; en los lóbulos inferiores, língula y lóbulo medio se asocia a pequeños focos de condensación e imágenes en banda periféricos. No se observa derrame pleural ni neumotórax. Grandes vasos mediastínicos con dilatación de la arteria pulmonar, mide 36 mm. Corazón de tamaño normal, no se observa derrame pericárdico. Adenopatía paratraqueal inferior derecha de 12 mm. Sin lesiones óseas de carácter agresivo. Disminución difusa de la densidad hepática, compatible con esteatosis.

Impresión:
Neumonía multifocal con patrón altamente sugerente de Covid 19. Dilatación de la arteria pulmonar. Adenopatía paratraqueal inferior derecha.